Tomografía computada de tórax

Descripción de hallazgos:
Tráquea y bronquios permeables, de calibre conservado. Parénquima pulmonar de estructura normal, sin focos de condensación ni nódulos sospechosos. Grandes vasos de trayecto y calibre normal. Corazón de tamaño normal. Pericardio sin alteraciones. Linfonodos hiliares y mediastínicos normales. EL timo ha aumentado de tamaño al comparar con estudio previo. Sus contornos se observan bien definidos y su estructura homogenea. En la región superior del mediastino, adyacente a la tráquea y la carótida interna se observa un ganglio levemente aumentado de tamaño, estaba presente en un estudio previo de enero y no presenta cambios en su tamaño. Estructura ósea normal.

Impresión:
Aumento de volumen del timo que con mayor probabilidad corresponde a una hiperplasia tímica secundaria a tratamiento con radioyodo